HALLAZGOS:
Vía aérea tráqueo bronquial principal permeable. Traqueocele posterolateral derecho, sin cambios. Persiste el engrosamiento de las paredes bronquiales principales y segmentarias. Leve enfisema paraseptal y centrolobulillar de predominio en lóbulos superiores, estable. Focos de atenuación en vidrio esmerilado en parche en ambos pulmones. Su distribución y extensión ha variado con respecto a examen previo. En algunas zonas se asocia a septos interlobulillares engrosados. No se observan signos de fibrosis. No se observa linfonodos mediastínicos mayores de 10 mm de diámetro menor. Calcificaciones parietales aorticas. Calcificaciones en el plano de la valvula aórtica. Calcificaciones en arterias coronarias Gran cálculo calcificado ocupando el lumen de la vesícula biliar. Resto sin cambios.

IMPRESIÓN:
Enfermedad pulmonar multifocal con patrón en vidrio esmerilado. El diagnóstico diferencial es amplio. Entre ellas cabe destacar infección por germen oportunista, neumonitis por hipersensibilidad. Enfisema pulmonar leve. Ateromatosis aortica y coronaria. Esclerosis calcificada de la valvula aórtica. Colecistolitiasis.